Informe de TC de tórax

Hallazgos:
Aorta torácica permeable de calibre normal, sin hematoma parietales ni flap de disección. Troncos supraaórticos permeables y de calibre normal. Tronco de la arteria pulmonar de calibre normal, no se observa trombos en sus ramas principales. Corazón de tamaño normal. No se observa derrame pericárdico. No se identifica adenopatías mediastínicas ni hiliares. No se observa derrame pleural. Vía aérea principal permeable. Opacidades en vidrio esmerilado bibasales, de aspecto hipoventilatorio. Esqueleto torácico sin lesiones destructivas.

Impresión:
AngioTC de tórax sin hallazgos significativos.